Hallazgos: Árbol traqueo-bronquial principal permeable. No se observa imágenes de condensación. En el lóbulo inferior izquierdo (imagen 173) se identifica una opacidad nodular mal definida de 7 mm, con tenue vidrio esmerilado adyacente. Superficie pleural y pericardio sin alteraciones. Corazón de tamaño normal. Calcificaciones en vasos coronarios izquierdos (Ca Score 10UA). Grandes vasos mediastínicos de calibre y trayecto conservado. Algunas placas ateromatosas calcificadas aórticas. No se observa linfonodos mediastínicos aumentados de tamaño. Esqueleto torácico sin lesiones destructivas ni infiltrativas evidentes.
Impresión: Opacidad nodular en LII, de naturaleza indeterminada. Se sugiere controlar evolución con tomografía computada de tórax de alta resolución en 6 a 8 semanas. Ateromatosis aortocoronaria.